Informe de TC de tórax

Descripción de hallazgos:
Árbol traqueo-bronquial principal permeable. Pulmones sin imágenes de condensación. Nódulo sólido de 5 mm en la língula (imagen 184). Dilatación y defectos de llene centrales de las ramas segmentarias de la arteria pulmonar apical y posterior del LSD, superior y basales del LID y basal anteromedial del lóbulo inferior izquierdo, compatibles con trombos agudos. El diámetro de la arteria pulmonar es de 24 mm. Cámaras cardiacas de tamaño conservado, con relación VD/VI < 1. El resto de los grandes vasos mediastínicos es de calibre y trayecto normales. Ductus arterioso permeable, mide 3 mm. No se identifica derrame pleural. No se observa linfonodos mediastínicos aumentados de tamaño. Lesiones radiolúcidas en los cuerpos vertebrales de T12 y L1, de borde esclerótico, de aspecto no agresivo. Otras múltiples pequeñas imágenes hipodensas en los cuerpos vertebrales, inespecíficas. Nódulo tiroideo derecho, de centro hipodenso de 21 x 15 mm.

Impresión diagnóstica:
Tromboembolismo pulmonar segmentario bilateral de aspecto agudo, sin signos de sobrecarga derecha. Nódulo tiroideo derecho. Ductus arterioso permeable.